TC de tórax
Hallazgos: Árbol tráqueo-bronquial principal permeable. Grandes vasos mediastínicos de trayecto y calibre normal. Catéter venoso subclavio derecho con extremo distal en vena cava superior. Pulmones parcialmente insuflados, imágenes de condensación bibasales posteriores, asociados a leve derrame pleural bilateral. Pequeñas opacidades pulmonares subpleurales y adyacentes a las condensaciones basales No se observa linfonodos mediastínicos aumentados de tamaño. Corazón de tamaño normal. Sonda enteral avanzada hasta el abdomen.
Impresión: Condensaciones pulmonares bibasales, que pueden corresponder a focos de neumonía. Pequeñas opacidades centrolobulillares bilaterales, que pueden estar en contexto de fenómenos de bronquiolitis. Leve derrame pleural bilateral.